Informe de TC de tórax
Hallazgos: Vía aérea principal permeable. No se observa focos de condensación. Nódulo sólido de contornos lobulados en el segmento basal lateral del lóbulo inferior izquierdo, mide 11 mm (previo 9 mm). Los restantes pequeños nódulos bilaterales no han variado de tamaño ni han aparecido otros nódulos. Cambios postquirúrgicos pulmonares derechos. Grandes vasos mediastínicos permeables y de calibre normal. Arteria subclavia derecha aberrante, como variante anatómica. Placas de ateroma de predominio hipodenso parietales aórticas. Corazón de tamaño normal. Calcificaciones en arterias coronarias. No se observa derrame pericárdico ni pleural. Reservorio de quimioterapia subcutáneo pectoral derecho con extremo de catéter en vena cava superior. No se observa lesiones óseas destructivas. Secuela de fractura costal derecha.
Impresión: Leve aumento de tamaño del nódulo pulmonar basal izquierdo. Resto del estudio sin variaciones significativas.